TC de tórax
Hallazgos: Árbol tráqueo-bronquial principal permeable. Grandes vasos mediastínicos de trayecto y calibre normales. Pulmones bien insuflados, sin sombras de condensación. Nódulo lingular adosado a la superficie pleural de 5mm. No se observa derrame pleural. No se observa linfonodos mediastínicos aumentados de tamaño. Corazón de tamaño normal.
Impresión: Nódulo pulmonar izquierdo de aspecto benigno. /addendum 10/18/2011 Addendum escrito por: Addendum: No se puede comparar con tomografia computada previa, dado que solo se cuenta con imagenes seleccionadas en placa, que no coinciden con el corte donde se aprecia el nodulo adosado a la superficie pleural identificado en tomografía computada realizada en nuestro centro. En el lobulo superior derecho se observa una densidad periferica triangular plana de aspecto residual, que no presenta cambios con respecto a examen previo.